Hallazgos: Arbol tráqueo bronquial principal permeable. Pulmones adecuadamente insuflados, no se observan imágenes de condensación ni nódulos mayores de 4 mm. Superficies pleurales y pericardio sin alteraciones. Corazón de tamaño normal. Grandes vasos mediastínicos de trayecto y calibre normales. No se observan linfonodos mediastínicos aumentados de tamaño . Linfonodos axilares bilaterales aumentados de tamaño hasta 11 mm. no confluentes. Esqueleto torácico sin lesiones.
Impresión: Examen sin hallazgos patológicos a nivel pulmonar. Adenopatías axilares.